Tomografía computada de tórax

Hallazgos:
Acentuado enfisema pulmonar. Bandas parenquimatosas densas en el vértice de ambos lóbulos superiores, de aspecto cicatricial, asociado a algunas calcificaciones. En el segmento lingular superior se observa un nódulo de contorno espiculado, de aproximadamente 1,8 cm de diámetro. Numerosas adenopatías mediastínicas e hiliares bilaterales, algunas de ellas con calcificaciones psamomatosas en su espesor. Las adenopatías mediastínicas son paratraqueales bilaterales, aortopulmonares, subcarinales y paraesofágica superior derecha. Las de mayor de tamaño alcanzan hasta 3 cm de diámetro aproximadamente. Ambos bronquios fuentes se observan parcialmente comprimidos por las adenopatías confluentes.

Impresión:
Enfisema pulmonar. Nódulo de aspecto neoplásico en el lóbulo superior izquierdo. Adenopatías hiliares y mediastínicas ipsi y contralaterales a la lesión pulmonar.